Informe de TC de tórax

Hallazgos:
Arbol traqueobronquial principal permeable. Se observan algunos tapones mucosos de bronquios subsegmentarios derechos. El derrame pleural derecho ha disminuido significativamente, actualmente con signos de organización en donde se realizó pleurodesis, y lóculos de leve mayor grosor hacia la región anterobasal y posterior adyacente al seno costofrénico. Persiste una condensación que se ubica en el plano de la cisura menor, de mayor extensión y grosor que en el estudio anterior, ocupando también el área donde se observaba un nódulo del lóbulo medio en el estudio anterior. Ha aparecido una lesión cavitada de 43 mm en su eje mayor, con paredes de 3 mm regulares que no realzan con contraste, ubicada en el segmento superior del lóbulo inferior derecho que se extiende hacia el lóbulo medio y que presenta leve cantidad líquido hacia inferior. Aparente comunicación con el árbol bronquial en el lóbulo medio. Nódulo de 7 mm en el lóbulo medio adyacente a la pleura mediastínica en el lóbulo superior derecho Moderado engrosamientos septal de contorno liso y bien definido en el lóbulo medio y segmento basal del lóbulo inferior derecho con bandas parenquimatosas adyacentes. Persisten las adenopatías mediastínicas e hiliares que han aumentado levemente de tamaño, mide hasta 15 mm en este control Grandes vasos mediastínicos de trayecto conservados. El tronco de la arteria pulmonar mide 32 mm. Corazón levemente aumentada tamaño. Pericardio sin alteraciones. Esqueleto torácico sin lesiones de aspecto traumático ni sustitutivo. Espondilosis dorsal. En las porciones visibles del abdomen se observa leve dilatación vesicular.

Impresión:
Disminución del derrame pleural derecho y cambios secundarios a pleurodesis. Condensación en el plano la cisura menor de mayor extensión en hígado anterior. Aparición de una lesión cavitada en lóbulo inferior derecho posiblemente en relación a una respuesta a su tratamiento. Engrosamiento septal basal derecha con respecto de un compromiso intersticial neoplásico. Adenopatías mediastínicas o hiliares de leve mayor tamaño.